Informe de TC de tórax
Hallazgos: Traquea y bronquios permeables, de calibre normal. Parénquima pulmonar de estructura conservada, sin focos de condensación ni nódulos. No se observa derrame pleural. Grandes vasos de trayecto y calibre conservado. Corazón de tamaño normal. Pericardio sin alteraciones. Linfonodos hiliares y mediastínicos normales.
Impresión: Examen sin evidencias de diseminación secundaria intra torácica.